Descripción de hallazgos: Tráquea y bronquios principales permeables. No se identifican imágenes de condensación ni nódulos pulmonares de aspecto sospechoso. Superficie pleural y pericardio sin alteraciones. Grandes vasos mediastínicos de trayecto y calibre normales. Corazón de tamaño normal. No se identifican adenopatías mediastínicas, hiliares ni axilares. Pequeño linfonodo retrocrural izquierdo de 5 mm, inespecífico. Esqueleto torácico sin lesiones de aspecto destructivo ni infiltrativo evidentes. Pequeña imagen cistoídea en séptimo arco costal izquierdo, de aspecto no agresivo.
Impresión: Examen sin evidencia de diseminación torácica de primario conocido.